INFORME DE TC DE TÓRAX
HALLAZGOS: Examen técnicamente adecuado, con buena opacificación de la arteria pulmonar y sus ramas. No se observan defectos de llene endovasculares en el árbol arterial pulmonar compatibles con trombos. Tronco de la arteria pulmonar de 27 mm de diámetro. Relación VD/VI < 1. Ambos valores en rango normal. Extensa ateromatosis calcificada de la aorta torácica y de sus ramas coronarias y troncos supraaorticos. Corazón aumentado de tamaño, con aumento de tamaño e hipertrofia concéntrica del VI. No se observa derrame pericárdico. Lesión paracardiaca izquierda con densidad liquida de 18 x 10 mm. No se observan linfonodos mediastínicos aumentados de tamaño. Árbol traqueo-bronquial principal permeable. Parénquima pulmonar impresiona sin imágenes evidentes de condensación ni nódulos mayores de 4 mm. Opacidad en banda basal izquierda de aspecto secuelar. No se observa derrame pleural. Esqueleto torácico sin lesiones óseas destructivas. Cambios degenerativos dorsolumbares multisegmentarios. Dilatación de los segmentos visibles de la vía biliar extrahepática de hasta 10 mm, con algunos elementos densos en su interior.
IMPRESIÓN: Examen negativo para tromboembolismo pulmonar. Cardiomegalia con crecimiento de VI. Extensa ateromatosis calcificada aortica y de sus ramas coronarias y troncos supraaórticos. Lesión paracardiaca izquierda, según lo descrito, sugerente de un quiste pericárdico.. Dilatación de la vía biliar extrahepática, asociado a coledocolitiasis. De estimarse clínicamente necesario, complementar con estudio dirigido.